Hallazgos: El nódulo sólido del segmento medial del lóbulo medio que medía 2 mm, ahora mide 6 mm. Otros nódulos pequeños de 2 a 3 mm han aumentado también levemente de tamaño, por ej un nódulo basal medial derecho de 2 mm actualmente mide 4 mm. También han aparecido otros nódulos de no más de 3 mm. Algunos nódulos visibles previamente permanecen estables. Bula en el lóbulo superior izquierdo permanece sin cambios. No se observan adenopatías mediastínicas, hiliares ni parietales. Vasos mediastínicos de calibre normal. No se observa derrame pleural. Leve derrame pericárdico sin cambios. Incidentalmente, se observa un nódulo suprarrenal derecho de naturaleza indeterminada y de quistes renales izquierdos. Estructura ósea sin hallazgos relevantes de consignar.
Impresión diagnóstica: Aumento de tamaño de algunos de los nódulos en control y aparición de otros de pequeño tamaño.